INFORME DE TC DE TÓRAX
HALLAZGOS: Tráquea y bronquios principales permeables, con impactaciones mucosas en bronquios segmentarios y subsegmentarios y engrosamiento bronquial difuso. Bronquiectasias cilíndricas en língula, lóbulo medio y lóbulo inferior izquierdo. En los segmentos posterior del lóbulo superior derecho, medial del lóbulo medio, língula y basales del lóbulo inferior izquierdo se observa pequeñas densidades nodulares centrolobulillares mal definidas en vidrio esmerilado. No se observa imágenes de condensación ni nódulos sospechosos. Bandas atelectásicas en segmento lateral del lóbulo medio y bibasales. Pleura sin alteraciones. Corazón de tamaño normal. Pericardio sin alteraciones. Grandes vasos mediastínicos de trayecto y calibre normales. No se observa linfonodos mediastínicos aumentados de tamaño. Esqueleto torácico sin lesiones traumáticas ni infiltrativas evidentes.
IMPRESIÓN: Bronquiectasias bilaterales de predominio basal izquierdo y signos inflamatorios de la vía aérea.